Informe de TC de tórax

Descripción de hallazgos:
Árbol traqueo - bronquial principal permeable. No se observa focos de condensación ni nódulos pulmonares mayores de 4 mm. Superficie pleural y pericardio sin alteraciones. Corazón de tamaño normal. Grandes vasos mediastínicos de trayecto y calibre normal. Placas de ateroma calcificadas aórticas. No se observa linfonodos mediastínicos hiliares ni axilares aumentados de tamaño. Esqueleto sin lesiones infiltrativas evidentes. Engrosamiento del plano cutáneo e Imágenes hiperdensas en la mama izquierda, compatibles con cambios post tratamiento. En el plano celular subcutáneo de la región dorsal superior izquierda se observa un nódulo con densidad partes blandas de 21 mm, redondeado, de contornos bien definidos.

Impresión:
Nódulo subcutáneo dorsal superior izquierdo, de naturaleza indeterminada. Ateromatosis aórtica.